Informe de TC de tórax

Hallazgos:
Examen técnicamente adecuado, con buena opacificación de la aorta torácica así como de la arteria pulmonar y sus ramas. Aorta torácica de calibre y trayecto conservados en todos sus segmentos, con algunas placas parietales calcificadas, sin evidencias de signos de síndrome aórtico agudo. No se identifican defectos de llene en la circulación pulmonar que sugieran trombos. Tronco de la arteria pulmonar 28 mm de diámetro. Cámaras cardíacas de tamaño normal, con relación VD/VI < 1. No se observan adenopatías mediastínicas. Árbol traqueo-bronquial principal permeable. Divertículo traqueal posterolateral derecho, sin cambios. Atelectasias bibasales subsegmentarias . No se identifican focos de condensación ni nódulos sospechosos. Superficies pleurales sin alteraciones. No se observa derrame pleural. Esqueleto ósea visible sin lesiones destructivas evidentes. Múltiples imágenes hepáticas hipovasculares, de aspecto quístico, sin cambios.

Impresión:
Examen sin evidencias de lesión aórtica aguda.